Tomografía computada de tórax
Descripción de hallazgos: Árbol traqueo-bronquial principal permeable. Condensación basal posterior derecha. Opacidades en vidrio esmerilado y nódulos centrolobulillares en ambos campos pulmonares de mayor magnitud a derecha. Engrosamiento del intersticio axial peribroncovascular. Superficies pleurales y pericardio sin alteraciones. Corazón levemente aumentado de tamaño. Grandes vasos mediastínicos de trayecto y calibre normales. En este estudio no dirigido, se identifican defectos de llene de central en las arterias segmentarias superior, basal posterior y basal lateral del lóbulo inferior derecho, rama segmentaria lateral del LM . Además existe un defecto de llene en la rama del segmento basal posterior izquierdo. No se observan linfonodos mediastínicos aumentados de tamaño. Esqueleto torácico sin lesiones traumáticas ni infiltrativas evidentes.
Impresión diagnóstica: Hallazgos compatibles con tromboembolismo pulmonar que compromete ramas para el LID, LM y LII, sin signos de sobrecarga ventricular derecha. Focos de condensación basal derecho sugerente de infarto pulmonar. Opacidades en vidrio esmerilado y nódulos centrolobulillares bilaterales de predominio a derecha, posiblemente en el contexto inflamatorio-infeccioso. Leve cardiomegalia.